Informe de TC de tórax
Hallazgos: Árbol traqueo-bronquial principal permeable. Leve engrosamiento difuso de las paredes bronquiales. No se observan focos de condensación ni nódulos sospechosos. Se identifican cuatro nódulos sólidos subpleurales: uno de 8 mm ubicado en segmento anterior del lóbulo superior derecho (imagen 127), otro de 7 mm ubicado en el segmento basal anteromedial del lóbulo inferior izquierdo (imagen 215), otros de 4 mm ubicados en el segmento apical del lóbulo superior derecho, lateral del lóbulo medio (164), basal lateral del lóbulo inferior izquierdo (254) y en segmento apicoposterior de lóbulo superior izquierdo (imágenes 57 y 88), todos de morfología . No se observa otros nódulos mayores de 3 mm. Leve enfisema paraseptal y trazas de enfisema centroacinar de predominio en lóbulos superiores. Superficies pleurales sin alteraciones. Corazón de tamaño normal. No se observa derrame pericárdico. Grandes vasos mediastínicos de trayecto y calibre normales. No se observa adenopatías mediastínicas, hiliares ni axilares. Pequeña lesión nodular hipodensa en el lóbulo tiroideo izquierdo de 4 mm. No se observa lesiones óseas traumáticas ni destructivas del esqueleto torácico. Pequeña hernia hiatal por deslizamiento.
Impresión: Nódulos pulmonares bilaterales, que por sus características, pudieran corresponder a linfonodos intrapulmonares. Leve enfisema pulmonar. Pequeño nódulo tiroideo izquierdo.